TOMOGRAFÍA COMPUTADA DE TÓRAX
HALLAZGOS: Vía aérea central permeable. Opacidades parcheadas en vidrio esmerilado bilaterales, algunas de ellas de morfología redondeada, de predominio periférico y en lóbulo superior izquierdo, donde se asocia a engrosamiento septal dando aspecto de empedrado. Compromete menos del 25% el parénquima. No se observan nódulos sospechosos. Superficies pleurales sin alteraciones. Corazón de tamaño normal. Pericardio fino. Grandes vasos mediastínicos de trayecto calibre normal. Algunas calcificaciones parietales aisladas aórticas. No se observan adenopatías mediastínicas. Tampoco hay evidencia de lesiones óseas de aspecto agresivo. Disminución difusa de la densidad hepática.
IMPRESIÓN DIAGNÓSTICA: Hallazgos pulmonares altamente sugerentes de neumonía por COVID-19. Ateromatosis aórtica leve. Esteatosis hepática difusa.